Informe de TC de tórax

Antecedentes:
ESP. Se cuenta con tomografía computada previa del 21 de febrero de 2015 para comparar

Hallazgos:
Tráquea y bronquios principales permeables. Estructuras vasculares mediastínicas de trayecto y calibre normales. Corazón de tamaño normal. Pericardio fino. No se observa linfonodos mediastínicos aumentados de tamaño. No se observa nódulos pulmonares sospechosos ni evidencia de enfermedad pulmonar intersticial difusa. Ha desaparecido el foco de atenuación en vidrio esmerilado en el segmento anterior de lóbulo superior derecho No se observa derrame pleural. Esófago de calibre normal. Numerosos linfonodos axilares bilaterales.

Impresión diagnóstica:
Sin evidencia de enfermedad pulmonar asociada a su enfermedad de base.